Informe de TC de tórax

Descripción de hallazgos:
Árbol traqueo-bronquial principal permeable. Persiste compromiso pulmonar difuso caracterizado por retículo fino, algunos quistes y bronquiectasias por tracción de predominio periférico y basal y algunos focos de panal, en la base derecha estos cambios presentan discreto aumento. Similar morfología y tamaño de la masa del segmento lateral del lóbulo medio previamente descrita, mide 5.4 cm en el plano axial (imagen 162), presenta amplio contacto con la pleura visceral. Corazón de tamaño normal. Extensa calcificaciones de arterias coronarias. Grandes vasos mediastínicos de trayecto calibre normal. Calcificaciones parietales del arco aórtico y aorta descendente. Algunas de las adenopatías mediastínicas conocidas han aumentado de tamaño. La adenopatía paratraqueal inferior izquierda antes medía 10 mm, ahora mide 14 mm. La adenopatía subcarinal antes medía 25 mm y ahora mide 30 mm en su eje menor. No se observan lesiones óseas traumáticas ni destructivas. Hernia hiatal por deslizamiento. Riñón derecho de tamaño disminuido, con una imagen hipodensa posiblemente quística.

Impresión:
Masa pulmonar en el lóbulo medio estable en tamaño, posiblemente neoplásica, asociada a aumento de tamaño de algunas adenopatías mediastínicas. Enfermedad pulmonar intersticial con patrón compatible con UIP, con mínima progresión. Ateromatosis aortocoronaria. Hernia hiatal.